Hallazgos: Tráquea y bronquios principal de calibre normal, permeables. Discreta bronquiectasia cilíndrica en lóbulo inferior derecho. Bandas atelectásicas subsegmentaria en lóbulo superior derecho y ambos lóbulos inferiores, sin variación. Persisten nódulos indeterminados de 2 mm del lóbulo superior derecho, sin cambios. No se han agregado lesiones nodulares pulmonares ni áreas de condensación. No se evidencia derrame pleural. Corazón de tamaño y configuración normales. Calcificación aislada valvular aórtico, sin cambios. Arteria pulmonar de calibre normal. Aorta de calibre normal, con placa ateroma calcificadas en las paredes. Vena cava superior permeable. Secuelas de trombosis venosa braquiocefálica recanalizada y moderada circulación colateral venosa, sin cambios. No se han agregado adenopatías mediastínicas ni axilares. Hernia hiatal y cambios postquirúrgicos de gastrectomía sin variación. No se han agregado lesiones óseas.
Impresión: Examen sin evidencias de diseminación al tórax por su patología de base Pequeños nódulos en lóbulo superior derecho, estables en 2 años benignos. No hay variaciones respecto del control tomográfico previo.